Tomografía computada de tórax
Antecedentes clínicos: Adenopatías mediastínicas. No se dispone de estudios previos para comparar.
Hallazgos: Vía aérea permeable. Parénquima sin focos de condensación o nódulos sospechosos. Pequeño linfonodo cisural izquierdo. Pleura normal. Aorta de trayecto y calibre conservado. Arteria pulmonar de calibre normal. Corazón normal. Adenopatías mediastínicas e hiliares bilaterales e intrapulmonares, homogéneas, sin calcificaciones y bien definidas. Miden hasta 13 mm de diámetro. Esófago normal. Estructura ósea sin lesiones. Pared torácica sin hallazgos. Nódulo tiroideo derecho de 13 mm. Abdomen: Colelitiasis. Adenopatías retroperitoneales de hasta 10 mm en el eje menor.
Impresión: Adenopatías mediastínicas, hiliares e intrapulmonares bilaterales. Adenopatías retroperitoneales.